INFORME DE TC DE TÓRAX

HALLAZGOS:
Árbol traqueo-bronquial principal permeable. No han aparecido imágenes de condensación ni nódulos sospechosos. Persisten sin variaciones significativas las bandas atelectásicas subsegmentarias lingular y en lóbulos inferiores y las opacidades reticulares subpleurales bilaterales en zona declive, probablemente por hipoinsuflación, asociada a escasas bronquiolectasias por tracción a derecha. No identifico derrame pleural ni pericárdico. Corazón de tamaño normal. Grandes vasos mediastínicos de trayecto y calibre normales. Ateromatosis aortocoronaria y vasos supraaórticos, sin cambios. No se observan linfonodos mediastínicos aumentados de tamaño. Esqueleto torácico sin lesiones de aspecto agresivo. Fracturas antiguas del tercio medio de la clavícula izquierda y algunos arcos costales ipsilaterales.

IMPRESIÓN:
Examen sin evidencia de focos de condensación. Resto del estudio sin variaciones.